Hallazgos:
Traquea y bronquios principales permeables. Pulmones expandidos. Nódulo en vidrio esmerilado de 5 mm en el segmento ápico- posterior del lóbulo superior izquierdo (imagen 44). Atelectasia en el segmento superior del lóbulo inferior izquierdo. No hay adenopatías mediastínicas. Corazón y grandes vasos de calibre y trayecto conservados.

Impresión diagnóstica:
Pequeño nódulo subsólido en lóbulo superior izquierdo, se sugiere controlar con tomografía en 6 o 12 meses.